Descripción de hallazgos:
Vía aérea principal permeable. Pulmones adecuadamente insuflados sin imágenes de condensación ni nódulos sospechosos. Nódulo calcificado de 3 mm en el segmento basal lateral del lóbulo inferior izquierdo. Superficie pleural y pericárdica sin alteraciones. Grandes vasos mediastínicos de calibre conservado. Mínimas placas calcificadas aórticas. Corazón de tamaño normal. No se observan linfonodos aumentado de tamaño en el mediastino. En particular no identifico adenopatías paratraqueales ni hiliares. No se observan lesiones óseas destructivas en el esqueleto torácico.

Impresión diagnóstica:
Estudio sin hallazgos patológicos significativos.